INFORME DE TC DE TÓRAX
HALLAZGOS: Artefacto de movimiento basal. Árbol traqueo-bronquial principal permeable. No se observa focos de condensación. Opacidad seudonodular y posiblemente residual del lóbulo superior derecho, sin cambios. Nódulos pulmonares de 8 mm (imagen 256) y 4 mm en lóbulo inferior derecho (imagen 249), sin cambios respecto a estudio previo. No hay derrame ni engrosamientos pleurales. Corazón de tamaño normal. Grandes vasos mediastínicos de calibre y trayecto normal. No se identifican adenopatías mediastínicas aumentadas de tamaño. Esqueleto torácico sin lesiones traumáticas ni infiltrativas evidentes. Reservorio de quimioterapia en región pectoral izquierda con catéter con extremo distal en vena cava superior.
IMPRESIÓN: Nódulos pulmonares sin cambios respecto estudio previo.